Descripción de hallazgos: Se obtiene una adecuada opacificación de la arteria pulmonar y sus ramas. El tronco de la arteria pulmonar es de calibre normal ( mide 2.7 cm.) Se observan defectos de llene endoluminales compatibles con trombos a nivel de la bifurcación de la rama derecha con extensión hacia la rama del segmento anterior del lóbulo superior derecho , rama interlobar y rama segmentaria basal lateral. También hay compromiso de la rama descendente izquierda con extensión hacia arterias segmentaras basales. Imagen en vidrio esmerilado y atelectasias basales bilaterales. Resto del parénquima pulmonar sin alteraciones. No observo derrame pleural. Corazón de tamaño normal. Sin imágenes cavitarias sugerentes de trombos. Relación VD/VI menor a 1. No observo derrame pericárdico.
Impresión: TEP agudo en los segmentos descritos, sin signos de sobrecarga ventricular derecha.